Descripción de hallazgos:
Vía aérea central permeable. Engrosamiento difuso de las paredes bronquiales. Bronquiectasias quísticas subsegmentarias en segmento superior y anteromedial del LII, lingular inferior y apicoposterior del LSI. Dos opacidades parcheadas en vidrio esmerilado periféricas en el segmento apical de LSD. No se observa nódulos sospechosos ni focos de condensación. Pequeños nódulos calcificados benignos. Bandas atelectásicas bibasales y lingular. Superficies pleurales y pericardio sin alteraciones. Leve dilatación de las cámaras derechas. Adelgazamiento del miocardio en región apical del VI. Calcificaciones coronarias y en plano valvular aórtico. Grandes vasos mediastínicos de trayecto y calibre normal. Ateromatosis mixta aórtica y supraaórtica. Origen común de tronco braquiocefálico derecho y ACC izquierda como variante. Linfonodo prominente epipericárdico derecho de 5 mm. No se observa adenopatías mediastínicas. No se observa lesiones óseas de aspecto agresivo. Cambios degenerativos multisegmentarios de la columna dorsal con leve acuñamiento anterior de cuerpos vertebrales dorsales medios.

Impresión diagnóstica:
Hallazgos pulmonares indeterminados para neumonía por COVID-19. Considerar este y otros diagnósticos diferenciales. Bronquiectasias quísticas subsegmentarias izquierdas. Leve dilatación atrio-ventricular derecha. Adelgazamiento miocárdico apical del VI de aspecto secuelar. Ateromatosis aortocoronaria y supraaórtica. Degeneración esclerótica valvular aórtica.